HALLAZGOS:
Árbol tráqueo-bronquial principal permeable. Grandes vasos mediastínicos de trayecto y calibre normal. Pequeños nódulos pulmonares en ambos pulmones, sin cambios con respecto a examen previo, menores de 3 mm de diámetro. No se observa derrame pleural. No se observa linfonodos mediastínicos aumentados de tamaño. Corazón de tamaño normal. Pequeña hernia diafragmatica posterior derecha con contenido adiposo.

IMPRESIÓN:
Pequeños nódulos pulmonares, sin cambios.